Hallazgos: Examen técnicamente adecuado, con buena opacificación de la arteria pulmonar y sus ramas. Defectos de llene centrales sugerentes de trombosis que comprometen las ramas segmentarias anterior del LSD, medial del LM, interlobar derecha, superior del LID, subsegmentaria singular superior del LSI, intermediaria izquierda, segmentaria apicoposterior del LII, y segmentarias basal anterior y lateral. Tronco de la arteria pulmonar de 26 mm de diámetro. Cámaras cardiacas de tamaño conservado, con relación VD/VI = 1. Grandes vasos mediastínicos sin alteraciones. No se observan linfonodos mediastínicos aumentados de tamaño. Superficies pleurales y pericardio sin alteraciones. Bronquiectasias superiores bilaterales más evidentes en el LSI, algunas con ocupación por mucosidades. Focos de condensación de base pleural, asociados a vidrio esmerilado, mal definidas, en los segmentos posterior del LSD y superior del LID. Tenues opacidades en vidrio esmerilado con elementos reticulares en segmentos basales del LII. Engrosamiento septal aislado en el LSD. Esqueleto torácico sin lesiones. Hernia de Bochdalek con contenido adiposo derecha.
Impresión: Tromboembolismo pulmonar multisegmentario bilateral, con signos de sobrecarga cardiaca derecha. Pequeños focos de condensación derechos y vidrio esmerilado bilateral que pueden estar en contexto del TEP )infarto-hemorragia) o corresponder a cambios inflamatorios. Bronquiectasias bilaterales